HALLAZGOS: Tráquea y bronquios principales, permeables. Nódulo calcificado de 4 mm en segmento apicoposterior del lóbulo superior izquierdo (imagen 47), benigno. Bandas parenquimatosas de aspecto atelectásico, con calcificación y dilataciones bronquiales en segmento medial del lóbulo medio y lingular inferior, de aspecto cicatricial. Se asocia la presencia de imágenes de impactación mucosa y leve engrosamiento de las paredes bronquiales. Bandas atelectásicas subsegmentarias en ambas bases pulmonares. No se identifican focos de condensación. No se observa derrame pleural ni pericárdico. Pequeña lobulación del hemidiafragma derecho, sin significado patológico. Corazón de tamaño conservado. Calcificaciones en el plano del anillo mitral y en arterias coronarias. Tronco arterial pulmonar de calibre normal, mide 28 mm. Aorta torácica de calibre normal, con placas de ateroma calcificadas. Tronco vasculares supraaórticos elongados, con algunas placas ateromatosas en sus orígenes. No se observan adenopatías mediastínicas. Algunos linfonodos calcificados mediastínicos e hiliares bilaterales. Glándula tiroides con nódulos hipodensos de hasta 10 mm a derecha. Pequeña hernia hiatal por deslizamiento. No se identifican lesiones óseas destructivas en esqueleto torácico. Cambios degenerativos de la columna dorsal. Nódulo suprarrenal izquierdo de 15 mm, con densidad de 44 UH, que no posible caracterizar adecuadamente en este estudio no dirigido.
IMPRESIÓN: Leve engrosamiento bronquial difuso, con algunas imágenes de impactación mucosa, como signos de compromiso inflamatorio de la vía aérea. Bandas atelectásicas de aspecto cicatricial en lóbulo medio y língula. Ateromatosis aortocoronaria y de troncos supraaórticos. Pequeña hernia hiatal. Nódulos tiroideos. Nódulo suprarrenal izquierdo de naturaleza indeterminada.